TC DE TÓRAX

HALLAZGOS:
Vía aérea principal permeable. No se observa focos de condensación ni nódulos pulmonares sospechosos. No se observa derrame pleural. Superficie pleural lisa. Grandes vasos mediastínicos de calibre conservado. Calcificaciones parietales aórticas en la raíz, en el arco y la aorta descendente, sin compromiso significativo de la aorta ascendente. El score de calcio del la válvula aórtica es de 1240,6 UA. Calcificación en el origen de la arteria subclavia izquierda. Corazón de tamaño normal, no se observa derrame pericárdico. Calcificaciones en las arterias coronarias. No se identifica adenopatías mediastínicas o hiliares. Esqueleto torácico sin lesiones destructivas. Nódulos hipodensos hepáticos de aspecto quístico, el mayor a 26 mm en el segmento VII. Nódulo hipodenso con calcificación periférica en el riñón derecho de 31 mm, posiblemente quiste.

IMPRESIÓN:
Signos de valvulopatía aórtica. Ateromatosis aortocoronaria.